Informe de TC de tórax
Hallazgos: Tráquea y bronquios principales permeables. Estructuras vasculares mediastínicas de trayecto y calibre normales. Linfonodos mediastínicos menores de 10 mm de diámetro en el eje menor. Derrame pleural izquierdo de leve a moderada cuantía, con bandas atelectásicas en el parénquima pulmonar adyacente. Banda atelectásica subsegmentaria en el lóbulo inferior derecho. Nódulo pulmonar calcificado de aspecto benigno en el segmento basal anteromedial del lóbulo inferior izquierdo. Corazón de tamaño normal. Pericardio fino.
Impresión: Derrame pleural izquierdo con atelectasia pasiva en parénquima pulmonar adyacente.